Informe de TC de tórax
Hallazgos: Tráquea, vía aérea central permeables. Pulmones de volumen, y arquitectura conservados. Pequeños nódulos de 2 mm , en lóbulos superior e inferior derechos, que en este control impresionan calcificados (imagen 75, 99). Finas bandas de atelectasia en ambas bases pulmonares. Superficies pleurales, pericardio sin alteración. Corazón y vasos del mediastino de calibre y trayecto normal, calcificación leve en la aorta y arterias coronarias. Linfonodos mediastínicos de menos de 10 mm, no confluentes. Reservorio subcutáneo en pared torácica superior izquierda, extremo distal del catéter en vena cava superior.
Impresión: Pequeños nódulos pulmonares de aspecto benigno. Ateromatosis aortocoronaria.